Tomografía computada de tórax
Hallazgos: Árbol traqueo-bronquial principal permeable. Pulmones adecuadamente insuflados, sin imágenes de condensación. Pequeños nódulos pulmonares derechos menores de 4 mm (imágenes 66, 79, 81,121), sin cambios. Nódulo en vidrio esmerilado de 7mm en segmento apicoposterior del lóbulo superior izquierdo (imagen 49) que no estaba presente en el examen previo. Superficies pleurales y pericardio sin alteraciones. Corazón de tamaño normal. Grandes vasos mediastínicos de trayecto y calibre normales. No se observan linfonodos mediastínicos, hiliares supraclaviculares o axilares aumentados de tamaño. Reservorio de quimioterapia en región pectoral derecha, con extremo distal del catéter en la aurícula derecha. Esqueleto torácico sin lesiones óseas destructivas.
Impresión: Pequeños nódulos pulmonares derechos estables en tamaño. Nódulo pulmonar en vidrio esmerilado en el lóbulo superior izquierdo de aparición reciente.